TC de tórax

Antecedentes clínicos de trasplante hepático, daño hepático crónico , insuficiencia hepática. Estudio pre trasplante. Tráquea y bronquios principales de bifurcación de calibre normal, permeables. Múltiples focos parchados en vidrio esmerilado pulmonares bilaterales de predominio en áreas dependientes de ambos lóbulos inferiores. Se asocian a áreas condensantes segmentos superiores y basal posterior de ambos lóbulos inferiores. Derrame pleural derecho con espesor de 23 mm. Cavidad pleural izquierda libre. Corazón aumentado globalmente de tamaño, moderado derrame pericárdico. Calcificación aórtica y de arterias coronarias. Arteria pulmonar de calibre aumentado, de 32 mm. Aorta de calibre normal, con placa de ateroma calcificadas en las paredes. Vena cava superior y troncos vasculares supraórticos de calibres conservados. Catéter venoso subclavio derecho con extremo distal en vena cava superior. No se identifican adenopatías mediastínicas ni axilares. Esófago sin lesiones. No se identifican lesiones óseas de carácter destructivo. Cambios degenerativos de la columna dorsal. Trasplante hepático asociado a signos de daño hepático crónico, ascitis y esplenomegalia en segmento abdominales visibles. Signos de Hipertensión de portal.

Impresión:
Extenso compromiso parenquimatoso pulmonar con patrón predominante de relleno alveolar que probablemente representa edema, hemorragia alveolar no puede ser descartado. Moderado derrame pleural derecho. Moderado derrame pericárdico. Cardiomegalia global. Signos de hipertensión pulmonar. Ateromatosis aórtica y de arterias coronarias.